TC DE TÓRAX

DESCRIPCIÓN DE HALLAZGOS:
Adecuado contraste de la arteria pulmonar y sus ramas. No se observa defectos de llene sugerentes de trombos. Tronco arterial pulmonar de calibre normal. Corazón de tamaño normal, con adecuada relación entre sus cámaras. No se observa derrame pericárdico. Aorta torácica de calibre normal, con algunas calcificaciones parietales. No se identifica adenopatías. Pequeña hernia hiatal por deslizamiento. Derrame pleural laminar derecho. Ascenso del hemidiafragma derecho. Vía aérea principal permeable. No se observa focos de condensación. Opacidades en vidrio esmerilado de predominio basal y posterior, posiblemente hipoventilatorias. No se identifica nódulos pulmonares sospechosos. Esqueleto torácico sin lesiones destructivas. Imágenes focales hepáticas hipodensas, posiblemente quísticas en ambos lóbulos, la mayor en el segmento VI de 14 mm. Quiste renal derecho de aspecto simple exofítico de 52 mm.

IMPRESIÓN:
Sin evidencias de tromboembolismo pulmonar.